Informe de TC de tórax

Descripción de hallazgos:
Árbol traqueobronquial principal permeable, con contenido hipodenso en el lumen de la tráquea, posiblemente secreciones. Moderado a severo hidroneumotórax derecho, cuyo componente aéreo ocupa aproximadamente el 70% del espacio pleural, con condenido hiperdenso con algunas burbujas, que pueden corresponder a restos hemáticos. Leve desplazamiento de las estructuras de la línea media hacia la izquierda. Tubo de pleurostomía con extremos distal en el aspecto medial del ápice derecho. Atelectasia parcial del pulmón derecho, con algunas áreas de relleno alveolar e imágenes quísticas y bulas, la mayor 7 cm de diámetro, algunas con contenido denso. Material de sutura en el lóbulo superior derecho. Extenso enfisema centrolobulillar y paraseptal bilateral, de predominio en lóbulos superiores, con bulas bilaterales, a izquierda la mayor de 8.5 cm. No se observa derrame pleural ni neumotórax a izquierda. Grandes vasos mediastínicos de trayecto y calibre normales. Placas ateromatosas calcificadas en aorta. Cavidades cardíacas de tamaño normal. No se observa derrame pericárdico. No se observan linfonodos mediastínicas ni hilares aumentados de tamaño. Escasas burubujas de gas en el mediastino superior derecho. Moderado enfisema de las partes blandas del brazo, región cervical y pared toracoabdominal a derecha.

Impresión diagnóstica:
Moderado a severo hidroneumotórax derecho. Enfisema buloso bilateral. Moderado enfisema de partes blandas de la pared toracoabdominal y cervical a derecha y mínimo neumomediastino. Ateromatosis aórtica.